Descripción de hallazgos:
No se observan defectos de llene en el árbol arterial pulmonar compatibles con trombos. Tronco de la arteria pulmonar de 28 mm de diámetro. Cámaras cardiacas de tamaño conservado, con relación VD/VI < 1. Placas ateromatosas calcificadas, aórticas coronarias y en troncos supraaórticos. Linfonodo paratraqueal inferior derecho de 14mm de diámetro menor y subcarinal de 16 mm de diámetro menor. Calcificaciones pleurales bilaterales de en segmentos posteriores y cúpulas diafragmáticas. Leve- moderado derrame pleural bilateral. Pericardio sin alteraciones. Árbol traqueo-bronquial principal permeable, con secreciones traqueales. Opacidades nodulares en vidrio esmerilado bilaterales, asociado a engrosamiento del instersticio peribroncovascular.. Atelectasias subsegmentarias basales bilaterales. Esqueleto torácico sin lesiones traumáticas ni infiltrativas evidentes.

Impresión:
Examen sin evidencias de tromboembolismo pulmonar. Signos de edema instersticial, asociado a leve- moderado derrame pleural bilateral. Atelectasias subsegmentarias basales bilaterales. Placas pleurales calcificadas. Enfermedad ateromatosa.